Hallazgos: Árbol traqueo-bronquial principal permeable. No se observa imágenes de condensación. Tenues opacidades en vidrio esmerilado peribroncovasculares en lóbulos inferiores Nódulo paracisural adosado y de morfología poligonal de 5 mm en lóbulo medio, con aspecto de linfonodo intrapulmonar. Opacidades lineales y en banda de aspecto atelectásicas en língula. Opacidades subpleurales lineales bilaterales en regiones dependientes de lóbulos inferiores, posiblemente en contexto de hipoventilación por decúbito. No se observa derrame pleural. Pericardio sin alteraciones. Corazón de tamaño normal. Algunas calcificaciones en vasos coronarios. Grandes vasos mediastínicos de trayecto y calibre normales. Escasas placas ateromatosas hipodensas en aorta descendente. No se aprecian linfonodos mediastínicos aumentados de tamaño. Esqueleto torácico sin lesiones.
Impresión diagnóstica: Escasas opacidades en lóbulos inferiores de predominio peribroncovascular, posiblemente de origen inflamatorio. Ateromatosis aorto-coronaria.